Tomografía computada de tórax

Hallazgos:
Vía aérea principal permeable. No se observa focos de condensación. Nódulos calcificados de 2 mm en segmentos apical y anterior del lóbulo superior derecho, benignos. Nódulo de 4 mm en segmento superior del lóbulo inferior derecho, sin cambios respecto a examen previo. No se observa derrame pleural ni neumotórax. Grandes vasos mediastínicos de trayecto y calibre normal. Corazón de tamaño normal. No se observa linfonodos mediastínicos mayores de 10 mm. Reservorio de quimioterapia en pared torácica anterior izquierda, con catéter con extremo en vena cava superior.

Impresión:
Nódulo pulmonar del lóbulo inferior derecho de naturaleza indeterminada, sin cambios.